TC DE TÓRAX

HALLAZGOS:
Árbol traqueo-bronquial principal permeable. Secreciones traqueales. No se observa imágenes de condensación ni nódulos mayores de 5 mm. Derrame pleural moderado bilateral, de leve mayor cuantía respecto a TC previo. Atelectasias basales de lóbulos inferiores, que han aumentado a derecha. Leve derrame pericárdico. Corazón de tamaño normal. Grandes vasos mediastínicos permeables, de trayecto y calibre normal. No se observa linfonodos mediastínicos aumentados de tamaño. Nódulos tiroideos bilaterales, el mayor a izquierda, heterogéneo, de 17 mm. Catéter venoso central subclavio derecho, con extremo distal insinuado en aurícula derecha. Resolución completa de las masas paravertebrales descritas previamente. Lesión ósea lítica del manubrio esternal de aspecto no agresivo, sin cambios. Secuelas de fractura del segundo arco costal anterior izquierdo. Pequeñas imágenes hipodensas en cuerpos vertebrales dorsales inferiores y lumbares, sin cambios.

IMPRESIÓN:
Resolución de las masas paravertebrales. Leve aumento del derrame pleural bilateral, actualmente moderado. Leve derrame pericárdico. Aumento de las atelectasias en lóbulos inferiores especialmente a derecha. Nódulos tiroideos bilaterales estables.